Hallazgos: Tráquea y bronquios permeables, de calibre conservado. Parénquima pulmonar de estructura normal, sin nódulos. Bandas lineales de aspecto atelectásico basal posterior bilateral. No se observa focos de condensación. No se observa derrame pleural. Grandes vasos de trayecto y calibre conservado. Corazón de tamaño normal. Pericardio sin alteraciones. Linfonodos hiliares y mediastínicos normales.
Impresión: Examen sin hallazgos sugerentes de neumonía.